Informe de TC de tórax
Descripción de hallazgos: Árbol traqueo-bronquial principal permeable. Disminución de tamaño de la masa sólida del segmento superior del lóbulo inferior izquierdo, actualmente mide 24 mm en su diámetro mayor (medía 44 mm). Se han agregado focos de condensación con broncograma aéreo en los segmentos superiores y basales mediales del lóbulo inferior derecho, y otro adyacente al aspecto más caudal y medial de la masa sólida, con dos relativo respeto subpleural Enfisema y enfermedad pulmonar intersticial sin cambios significativos. No se observan nódulos pulmonares sospechosos mayores a 5 mm. Superficies pleurales normales. Corazón y grandes vasos sin cambios. Ha disminuido de tamaño la adenopatía paratraqueal superior derecha, que actualmente mide 26 mm (antes 46 mm). También han disminuido de tamaño las adenopatías subaórtica, hiliar izquierda, supraclavicular izquierda, retrocurales bilaterales y subcarinales hasta menos de 10 mm. Linfonodos axilares de tamaño normal. Lesión ósea de aspecto secundario y fractura en cuerpo vertebral de T8 con fijación posterior transpedicular, sin cambios. No se han agregado nuevas lesiones óseas en el esqueleto torácico.
Impresión: Disminución de tamaño de la masa en lóbulo inferior izquierdo. Disminución de tamaño de todas las adenopatías mediastínicas. Aparición de focos de condensación en las regiones basales y mediales de los lóbulos inferiores, posiblemente relacionado al tratamiento con quimioterapia ¿neumonia organizada? El resto del estudio sin cambios significativos.